Descripción de hallazgos: Vía aérea principal permeable. No se observan focos de condensación. Nódulo pulmonar de 4 mm en el segmento apical del lóbulo superior derecho, sin cambios. No se observa derrame pleural. Grandes vasos mediastínicos de calibre conservado. Linfonodo paraaortico sin variaciones. Remanente de tejido timico en mediastino anterior. Corazón de tamaño conservado. Fractura de aspecto antiguo del 7º arco costal derecho.
Impresión: Pequeño nódulo pulmonar derecho estable en tamaño.